TC de tórax

Descripción de hallazgos:
Árbol traqueo-bronquial principal permeable. Enfisema centrolobulillar moderado de predominio en lóbulos superiores. No se observa imágenes de condensación ni nódulos sospechosos. Persisten atelectasias lineales en los segmentos basales del lóbulo inferior derecho. Superficies pleurales y pericardio sin alteraciones. Corazón con aumento de tamaño de las aurículas. Calcificaciones en arterias coronarias. Grandes vasos mediastínicos de trayecto y calibre normal. El tronco de la arteria pulmonar es de calibre normal y mide 22 mm. Ateromatosis calcificada y no calcificadas aórticas y del segmento proximal de los troncos supraaórticos. No se observa linfonodos mediastínicos aumentados de tamaño. Espondilosis dorsal multisegmentaria, no se observan lesiones óseas agresivas. Hernia diafragmática posterior derecha, con contenido adiposo. Se ha retirado el reservorio quimioterapia. Pequeño nódulo hiperdenso tiroideo derecho de 6 mm.

Impresión:
Sin evidencias de diseminación secundaria. Moderado enfisema centrolubulillar. Enfermedad ateromatosa aortocoronaria y de troncos supraaórticos. Leve dilatación biauricular.